TC de tórax
ANTECEDENTES CLINICOS: Falla respiratoria aguda. Obs TEP. Antecedente de enfermedad pulmonar intersticial. Se obtiene contraste adecuado en la arteria pulmonar y sus ramas. El tronco de la arteria pulmonar se observa dilatado (32 mm). No se observa defecto de llene sugerente de trombo hasta ramas segmentarias. Moderados artefactos de movimiento en ambos pulmones . Cámaras cardiaca de tamaño normal. Relación VD - VI menor a 1. Pulmones hipo insuflados. Opacidades en vidrio esmerilado en ambos pulmones, con zonas de mayor confluencia en el lóbulo superior izquierdo y ambos lóbulos inferiores. En el lóbulo superior derecho se observan algunas pequeñas condensaciones lobulillares, y densidades centro lobulillares. En algunas áreas se observan atelectasias por tracción lo que indica fenómenos de fibrosis.No se observa panalización. La aorta se observa de calibre dentro de límites normales. Hay algunas placas calcificadas en las paredes aórticas. Sonda transesofágica avanzada hasta abdomen.
Impresión diagnóstica: Examen negativo para tromboembolismo Enfermedad pulmonar difusa con elementos de fibrosis. Las áreas de vidrio esmerilado pueden corresponder a una sobre infección o a una fase acelerada de su enfermedad pulmonar intersticial de base. La presencia de densidades centro lobulillares y condensaciones lobulillares en el lóbulo superior derecho, son más sugerentes de un cuadro infeccioso.